Tomografía computada de tórax
Descripción de hallazgos: Vía aérea principal permeable. No se observa focos de condensación. Atelectasias bibasales. Cambios fibróticos periosteofíticos basales derechos. No se observa derrame pleural. Imágenes aisladas de enfisema centrolobulillar. Pequeño nódulo subpleural de 3 mm en lóbulo superior derecho. Pequeños nódulos pulmonares en el lóbulo superior derecho menores de 3 mm, sin cambios. No se observa nódulos pulmonares sospechosos. Grandes vasos mediastínicos permeables. Aumento de calibre del tronco arteria pulmonar y sus ramas principales hasta 33 mm. Corazón levemente aumentado de tamaño a expensas de las aurículas. Calcificaciones parietales aórticas. Filtro en vena cava inferior. Linfonodos mediastínicos de tamaño normal. Calcificaciones mamarias bilaterales. Cambios degenerativos en columna dorsal y leve disminución de altura de cuerpos vertebrales dorsales medios.
Impresión: Dilatación del tronco de la arteria pulmonar. Cardiomegalia leve. Ateromatosis aórtica.